INFORME DE TC DE TÓRAX
HALLAZGOS: Arbol traqueobronquial principal permeable. Focos de relleno alveolar en el segmento basal del lóbulo inferior derecho y la región central del lóbulo superior derecho, esto último asociado a opacidad reticular en vidrio esmerilado. Bandas parenquimatosas de aspecto atelectásico en el lóbulo inferior izquierdo. No observo signos de enfermedad pulmonar intersticial. Mínimo derrame pleural derecho. No se demuestra adenopatías mediastínicas, la aorta y la arteria pulmonar son de calibre normal. Corazón de tamaño normal. No hay alteraciones pericárdicas. Sonda enteral por esófago torácico con extremo distal a nivel de la unión gastroesofágica.
IMPRESIÓN: Opacidades de relleno alveolar multifocal en campo derecho, más probablemente de origen infeccioso.